TOMOGRAFÍA COMPUTADA DE TÓRAX

HALLAZGOS:
Tráquea y bronquios principales permeables, de calibre normal. Pulmones poco insuflados. No se observa nódulos, derrame pleural ni neumotórax. Atelectasias subsegmentarias y opacidades hipo ventilatorias bibasales. No se observa linfonodos mediastínicos mayores de 10 mm. Corazón de tamaño normal. No se observa derrame pericárdico. Grandes vasos mediastínicos de trayecto y calibre normal. Esqueleto torácico sin lesiones infiltrativas ni traumáticas evidentes.

IMPRESIÓN DIAGNÓSTICA:
Opacidades de aspecto hipo ventilatorias bibasales.